TC de tórax

Hallazgos:
Al comparar con estudio anterior ha disminuido el vidrio esmerilado y los signos de edema. Persiste un engrosamiento bronquial, y de los septos interlobulillares en las regiones apicales e inferiores. Ha disminuido significativamente el foco de condensación del lóbulo inferior izquierdo, persiste sólo en la región central asociado a una pequeña excavación de 8 mm. Se rodea de vidrio esmerilado y engrosamiento de partes blandas perihiliar. No se observa derrame pleural. Corazón aumentado de tamaño a expensas de las cavidades izquierdas. Arteria pulmonar de calibre conservado. Aorta torácica de trayecto y calibre normal. Al menos parte del ducto arterioso está permeable. Han disminuido levemente tamaño los linfonodos mediastínicos, el mayor de ellos subcarinal de 11 mm y medía 14 mm. Ganglios axilares levemente aumentados de tamaño, sin cambios. Estructura ósea sin lesiones destructivas o infiltrativas.